TOMOGRAFÍA COMPUTADA DE TÓRAX

HALLAZGOS:
Árbol tráqueo-bronquial principal permeable. Pulmones bien insuflados. Bronquiectasias bilaterales con impactación mucosa en lóbulo medio, língula y lóbulos inferiores. Los focos de condensación en língula y segmento posterior del LII, han disminuido de tamaño. No se observa derrame pleural. No se observa linfonodos mediastínicos aumentados de tamaño. Grandes vasos mediastínicos de trayecto y calibre normal. Corazón de tamaño normal.

IMPRESIÓN:
Remisión parcial de los focos de condensación pulmonar del LII. Bronquiectasias bilaterales con impactación mucosa en los segmentos descritos.